Tomografía computada de tórax
Descripción de hallazgos: Moderado derrame pleural derecho con material hiperdenso adherido a la pleura ( pleurodesis). Moderado derrame pleural izquierdo que ha disminuido levemente al comparar con estudio anterior. Condensación en ambos lóbulos inferiores mayor en el lado izquierdo, asociado al derrame. Opacidades de relleno alveolar de distribución peribronquial en el lóbulo superior izquierdo. Nódulo en el lóbulo superior derecho sin variación. La aorta descendente mide 3,7 cm, la descendente 2,7 y el tronco de la arteria pulmonar principal de 2,9 cm. Vías venosas con extremo en vena cava superior y otra insinuada en aurícula derecha. Corazón de tamaño normal. Pericardio normal. Calcificaciones en el cayado aórtico y arterias coronarias. Adenopatía paraesofágica de 19 mm, sin variación. Adenopatía supraclavicular izquierda y cervical derecha baja de 19 y 13 mm de diámetro respectivamente, también sin cambios. Tubo traqueal bien situado.
Impresión: Derrame pleural bilateral no hemático mayor en el lado izquierdo, que ha disminuido levemente al comparar con estudio anterior. Condensación en ambos lóbulos inferiores asociado al derrame posiblemente por atelectasia pasiva. Aparición de focos de relleno alveolar en el lóbulo superior izquierdo que pueden corresponder a un compromiso inflamatorio-infeccioso. Nódulos pulmonar derecho sin cambios Adenopatías paraesofágica, cervical inferior derecha y supraclavicular izquierda sin cambios.